TC de tórax
Hallazgos: Arteria pulmonar de calibre normal. Aorta torácica permeable, con una dilatación de su segmento ascendente que alcanza 45 mm, moderada ateromatosis del arco y segmento descendente. Corazón de tamaño normal. No observo adenopatías mediastínicas, tampoco en los hilios pulmonares ni regiones axilares. Tiroides difusamente aumentada de tamaño. Traquea y bronquios principales permeables. Varias bronquiectasias cilíndricas agrupadas, ubicadas en el segmento basal anterior del lóbulo inferior derecho, asociada a pequeñas imágenes de impactación mucosa bronquial. Nódulo calcificado en segmento lingular inferior. No observo derrame pleural ni pericárdico. No observo lesiones óseas.
Impresión diagnóstica: Dilatación de la aorta ascendente. No observo evidencias de diseminación torácica de primario conocido. Bronquiectasias y foco de impactación mucosa en lóbulo inferior derecho. Ateromatosis de la aorta torácica.